INFORME DE TC DE TÓRAX

DESCRIPCIÓN DE HALLAZGOS:
Vía aérea principal permeable. Tubo traqueal en posición baja, a 13mm de la carina. Discreta mejor insuflación pulmonar, sin embargo persiste la atelectasia casi completa de ambos lóbulos inferiores. En zonas algo más periféricas del parénquima pulmonar, donde antes eran visibles las extensas opacidades en vidrio esmerilado, algunas se han resuelto o bien disminuido de densidad, mientras que en las zonas más centrales se han agregado algunos focos de condensación bilaterales perihiliares. Persiste el leve engrosamiento septal liso. Se ha resuelto significativamente el derrame pleural bilateral, siendo actualmente mínimo. No se observa neumotórax. El tronco arteria pulmonar de 30 mm. Corazón de tamaño conservad. No se identifica derrame pericárdico significativo. No se observan linfonodos mediastínicos aumentados de tamaño. Sondas enterales avanzadas a abdomen. Catéteres epicutáneo y yugular derechos con extremo distal en aurícula derecha. Catéter epicutáneo izquierdo con extremo en vena subclavia izquierda, sin cambios y catéter yugular izquierdo en vena innominada. Algunos signos de edema del tejido adiposo subcutáneo de la pared toracoabdominal. No se observa lesiones óseas de aspecto agresivo.

IMPRESIÓN DIAGNÓSTICA:
Discreta mejor insuflación pulmonar, persistiendo atelectasia casi completa de los lóbulos inferiores. Persiste el compromiso por vidrio esmerilado con tendencia a la resolución en la periferia, agregándose en control actual focos de condensación perihiliares bilaterales. Resolución significativa del derrame pleural bilateral, siendo actualmente mínimo. Tubo traqueal en posición baja.